Informe de TC de tórax

Hallazgos:
Vía aérea central permeable. Cicatriz pulmonar parenquimatosa parcialmente calcificada apical posterior del lóbulo superior izquierdo con calcificaciones, sin cambios. Nódulo en vidrio esmerilado del lóbulo superior derecho, de 4 mm ( imagen 50). Nódulos de 2 mm en lóbulo superior izquierdo (imagen 88). Los nódulos descritos no han variado, y no observo nuevos nódulos. Superficies pleurales, pericardio sin alteraciones. Corazón y vasos mediastínicos de calibre y trayecto normal, mínima calcificación aórtica. Reservorio en pared torácica superior derecha con extremo distal del catéter en vena cava superior. Tiroides aumentada tamaño, con calcificaciones. En la imagen de abdomen superior se aprecia un cálculo de 5 mm en riñón derecho. No se observan lesiones óseas destructivas.

Impresión:
Pequeños nódulos pulmonares, que permanecen estables. Cicatriz parenquimatosa pulmonar de lóbulo superior izquierdo. Litiasis renal derecha.